Tomografía computada de tórax
Hallazgos: Vía aérea principal permeable. No se observa focos de condensación. La opacidad pulmonar focal polilobulada sólida peribroncovascular del segmento basal lateral del lóbulo inferior izquierdo ha disminuido de tamaño y densidad, actualmente mide en 27 x 12 mm y medía 28 x 17 mm. Los restantes nódulos y opacidades nodulares bilaterales de distribución aleatoria no presentan cambios significativos de tamaño, algunos determinan leve dilatación bronquiolar. Pequeños quistes aéreos de pared fina del lóbulo inferior derecho, inespecíficos y sin cambios. Grandes vasos mediastínicos permeables y de calibre normal. Reservorio de quimioterapia pectoral subcutáneo derecho, con extremo de catéter en vena cava superior. Leve dilatación de arterias bronquiales. Corazón de tamaño normal, no se observa derrame pericárdico. Tampoco se observaron adenopatías ni derrame pleural. Sin lesiones óseas de carácter destructivo.
Impresión: Disminución de tamaño y densidad de la opacidad pulmonar focal del lóbulo inferior izquierdo. Resto del estudio sin cambios significativos.